Descripción de hallazgos:
Árbol tráqueo-bronquial principal permeable. Grandes vasos mediastínicos de trayecto y calibre normales. Aorta ascendente mide 28 mm. y su porción descendente alcanza los 23 mm. El tronco de la arteria pulmonar mide 23 mm. Pulmones bien insuflados, sin imágenes de condensación. Nódulo sólido de bordes bien definidos de 4mm en segmento lateral de LM, con esbozo de broncograma aereo. No se observa derrame pleural. No se observa linfonodos mediastínicos aumentados de tamaño. Corazón de tamaño normal.

Impresión:
Nódulo pulmonar en LM.